INFORME DE TC DE TÓRAX

Antecedentes clínicos de tumor maligno renal. Se dispone de tomografía computada de agosto del 2018 para comparar. Hallazgos. Tráquea y bronquios de calibre normal, permeables. Persisten nódulos de 3 mm en el segmento basal lateral del lóbulo inferior izquierdo (imagen 208) y en el segmento basal lateral del lóbulo inferior derecho (imagen 181), sin variación de tamaño. No se han agregado otros nódulos pulmonares ni áreas de condensación. Enfisema centrolobulillar y quistes pulmonares bilaterales, sin variación. No se ha agregado derrame pleural. Corazón de tamaño normal. Arteria pulmonar de calibre normal. Aorta calibre y trayecto normales. No se identifica adenopatías en mediastino. No se han agregado lesiones óseas. Pequeño nódulo esclerótico de 6 mm en el cuerpo vertebral de T1, de aspecto no agresivo y sin cambios.

IMPRESIÓN:
Pequeños nódulos pulmonares bilaterales, estables. Enfisema y quistes pulmonares bilaterales sin variación.